Tomografía computada de tórax
Hallazgos: Árbol traqueo-bronquial principal permeable. Tubo orotraqueal a 18 mm de la carina. Condensaciones - atelectasias de ambos lóbulos inferiores en los segmentos superiores y basales posteriores, asociado a atelectasias subsegmentarias y fenómenos hipoventilatorios también de ambas bases. No identifico derrame pleural ni pericárdico. Corazón de tamaño normal. Grandes vasos mediastínicos de trayecto y calibre normales. Ateromatosis aórtica y de vasos supraaórticos. No se observan linfonodos mediastínicos aumentados de tamaño. Esqueleto torácico sin lesiones aspecto agresivo. En el segmento visible del abdomen se identifica contenido denso dentro de la vesícula compatible con colecistolitiasis.
Impresión diagnóstica: Condensación - atelectasia en ambos lóbulos inferiores. Tubo orotraqueal en situación baja. Ateromatosis aórtica y de vasos supraaórticos. Colecistolitiasis.